TOMOGRAFÍA COMPUTADA DE TÓRAX
HALLAZGOS: Árbol traqueo-bronquial principal permeable con engrosamiento parietal difuso. Algunas secreciones en el bronquio fuente derecho. Enfisema centrolobulillar confluente y paraseptal sustancial de predominio en lóbulos superiores. Han desaparecido los nódulos cavitados mencionados previamente y han disminuido significativamente en número y densidad los nódulos en vidrio esmerilado centroacinares. No han aparecido nuevos nódulos. Dos nódulos sólidos en el pulmón derecho y uno pequeño en la base izquierda, sin cambios (imágenes 90, 237 y 253). No se identifica imágenes de condensación. No se observa derrame pleural ni pericárdico. Corazón de tamaño normal. Stent en arteria CD. Grandes vasos mediastínicos de trayecto y calibre normales. Ateromatosis aortocoronaria. No se identifica linfonodos mediastínicos aumentados de tamaño. Esqueleto torácico sin lesiones traumáticas ni destructivas. Pequeña hernia hiatal por deslizamiento.
IMPRESIÓN DIAGNÓSTICA: Control de histiocitosis de células de Langerhans, con significativa disminución del compromiso nodular. También hay reducción significativa de los nódulos en vidrio esmerilado bilaterales. Enfisema pulmonar. Ateromatosis aortocoronaria.